INFORME DE TC DE TÓRAX

DESCRIPCIÓN DE HALLAZGOS:
Árbol traqueo-bronquial principal permeable. Pulmones poco insuflados. Leve derrame pleural izquierdo asociado a atelectasia pasiva de los segmentos basales del lóbulo inferior izquierdo y bandas atelectásicas bibasales. No se observan focos de condensación. Pequeños focos de vidrio esmerilado a derecha. No se observan nódulos. Grandes vasos mediastínicos sin alteraciones. Pequeñas adenopatias paratraqueales, subcarinales y paraaórticas. Corazón de tamaño normal

IMPRESIÓN DIAGNÓSTICA:
Leve derrame pleural izquierdo asociado a atelectasia pasiva de los segmentos basales del lóbulo inferior izquierdo. Pequeñas adenopatias paratraqueales, subcarinales y paraaórticas inespecíficas.